TC DE TÓRAX

DESCRIPCIÓN DE HALLAZGOS:
Árbol traqueo bronquial principal permeable. Divertículos traqueales, el de mayor tamaño de 6 x 4 mm. Secreciones mucosas en bronquio derecho. Compromiso pulmonar difuso caracterizado por opacidades reticulares bilaterales, de predominio periférico asociadas a bronquiolectasias y bronquiectasias por tracción y opacidades en vidrio esmerilado de predominio en segmentos basales. No se observa un claro gradiente ápico-caudal. Algunas áreas de panalización incipiente en bases pulmonares. Sin progresión con respecto a estudio previo. Aumento de tamaño lesión quística subpleural ubicada en el LSI que actualmente mide 60x48 mm (en estudio previo medía 37 x 25 mm). No se observan focos de condensación. No se observa derrame pleural. Superficie pleural y pericardio sin lesiones. Corazón de tamaño normal. Grandes vasos mediastínicos de trayecto habitual. El tronco de la arteria pulmonar mide 32 mm. Adenopatía paratraqueal derecha de 10mm e hiliares bilaterales, sin cambios. No se observan lesiones óseas infiltrativas en esqueleto torácico. Imágenes de densidad cálcica en el trayecto de pared esofágica.

IMPRESIÓN:
Enfermedad pulmonar intersticial difusa fibrosa con patrón de NSIP. Sin progresión con respecto a estudio previo. Lesión quística en lóbulo superior izquierdo, de mayor tamaño que en estudio previo. Aumento de calibre de tronco de la arteria pulmonar, sin cambios.